Informe de TC de tórax
Hallazgos: Tráquea y árbol bronquial principal permeable. No se observa focos de condensación. Nódulo sólido de 3 mm en el segmento basal posterior del lóbulo inferior izquierdo (imagen 173). Otro nódulo sólido subpleural de 4 mm en el lóbulo medio (imagen 196) y poligonal con aspecto de linfonodo intrapulmonar. En el segmento posterior del lóbulo superior derecho se observa un pequeño nódulo calcificado, benigno. Finas bandas atelectásicas en lóbulos inferiores y segmento posterior del lóbulo superior derecho. Corazón de tamaño normal. Pericardio sin lesiones. Grandes vasos mediastínicos de trayecto conservado. El tronco de la arteria pulmonar de 30 mm. Catéter PICC line derecho con extremo distal en aurícula derecha. No se observa linfonodos mediastínicos mayores de 10 mm. Pequeñas adenopatías axilares bilaterales. Pequeña imagen densa en el receso diafragmático posterior derecho, inespecífica. No se observa lesiones óseas de aspecto agresivo. Hepatoesplenomegalia. Ginecomastia.
Impresión: Pequeño nódulo pulmonar basal izquierdo de naturaleza indeterminada.